TC DE TÓRAX

DESCRIPCIÓN DE HALLAZGOS:
Árbol traqueo-bronquial principal permeable. Pulmones adecuadamente insuflados, sin imágenes de condensación ni nódulos sospechosos. Nódulos calcificados de 7 mm en el segmento superior del lóbulo inferior derecho y en el segmento basal anteromedial del lóbulo inferior izquierdo, menor a 2 mm, benignos. Pequeño nódulo de 2 mm en el segmento basal lateral del lóbulo inferior izquierdo (imagen 213), inespecífico, puede corresponder a pequeña impactación mucosa. Superficies pleurales y pericardio sin alteraciones. Corazón de tamaño normal. Grandes vasos mediastínicos de trayecto y calibre normales. No se observa linfonodos mediastínicos aumentados de tamaño. Esqueleto torácico sin lesiones traumáticas ni infiltrativas evidentes.

IMPRESIÓN:
Control de cáncer cervicouterino, sin evidencia de diseminación intratorácica.